Tomografía computada de tórax
Antecedentes clínicos: Derrame pericárdico, Obs neoplásico. Cáncer de mama izquierda hace 20 años. No se cuenta con tomografías previas.
Hallazgos: Artefacto por movimiento respiratorio, que degrada la calidad de la imagen. Vía aérea principal permeable. Secuelas actínicas en el lóbulo superior izquierdo. Atelectasias bibasales. No se observa nódulos pulmonares sospechosos. Leve derrame pleural bilateral. Superficies pleurales lisas. Grandes vasos mediastínicos permeables y de calibre conservado. Calcificaciones parietales aórticas y en troncos supraaórticos. Corazón de tamaño normal. Calcificaciones coronarias y en el plano valvular aórtico. Moderado derrame pericárdico. Linfonodos mediastínicos de tamaño normal. No se observa adenopatías axilares. Pequeños nódulos hipodensos tiroideos bilaterales. Catéter central derecho con extremo distal en vena cava superior. Esqueleto torácico sin lesiones destructivas. Pectus excavatum inferior.
Impresión: Leve derrame pleural bilateral y moderado derrame pericárdico. Ateromatosis aortocoronaria y de troncos supraaórticos. Pequeños nódulos tiroideos.